INFORME DE TC DE TÓRAX

DESCRIPCIÓN DE HALLAZGOS:
Árbol traqueobronquial principal permeable. Pequeño traqueocele posterosuperior derecho. No se observa focos de condensación ni derrame pleural. Atelectasias subsegmentarias en lóbulos inferiores. Múltiples nódulos sólidos pulmonares bilaterales de distribución al azar, el mayor en el segmento basal posterior del lóbulo inferior derecho que mide 12 mm. Corazón de tamaño normal. Grandes vasos mediastínicos de calibre y trayecto conservados. Calcificaciones parietales aórticas, en troncos supraaórticos y en arterias coronarias. Leve cantidad de líquido pericárdico. No se identifican linfonodos mediastínicos aumentados de tamaño. Esqueleto óseo sin lesiones destructivas.

IMPRESIÓN DIAGNÓSTICA:
Nódulos pulmonares bilaterales compatibles con implantes secundarios. Ateromatosis aórtica, de troncos supraaórticos y arterias coronarias.